TOMOGRAFÍA COMPUTADA DE TÓRAX
HALLAZGOS: Árbol traqueo-bronquial permeable. Se mantiene engrosamiento difuso de paredes de ambos bronquios principales. Pulmones bien insuflados. No se observan imágenes de condensación. Nódulo en segmento superior de LII de mismo tamaño que en examen previo (imagen 179). No se observan otros nódulos mayores de 4 mm. Persisten opacidades centrolobulillares en lóbulos superiores derechos, mayor a derecha. No se observa derrame pleural ni pericárdico. Corazón de tamaño normal. Grandes vasos mediastínicos de calibre y trayecto conservados. Adenopatías hiliares derecha, paratraqueal superior derecha, paratraqueales inferiores derechas e izquierdas y subcarinal de menor tamaño. Dos de ellas medidas previamente actualmente miden 12,4 y 14,5 mm en el eje corto (medían 14 y 18,7 mm. respectivamente), Adenopatía cervical inferior izquierda de igual tamaño que en examen previo. Esqueleto óseo sin lesiones traumáticas ni destructivas.
IMPRESIÓN DIAGNÓSTICA: Control de nódulo pulmonar izquierdo estable. Adenopatías mediastínicas de menor tamaño respecto a estudio previo.